Tomografía computada de tórax

Descripción de hallazgos:
La masa del lóbulo medio no ha cambiado significativamente de tamaño. El pulmón derecho está disminuido de volumen y se aprecian múltiples septos engrosados y engrosamiento de las paredes bronquiales, lo que sugiere una linfangitis carcinomatosa, hallazgo que estaba presenta en examen anterior y tampoco importantes variaciones. Ha aumentado levemente el derrame pleural derecho especialmente el lóculo que se ubica en la región posterior y se extiende hasta craneal. En el pulmón izquierdo no se observa alteraciones. Grandes vasos de configuración y calibre normal. Linfonodos hiliares y mediastínicos sin variación. No se observan evidentes imágenes de trombo en arterias pulmonares en este examen.

Impresión diagnóstica:
Examen sin cambios significativos al comparar con estudio previo de Enero del 2010.